Tomografía computada de tórax
Hallazgos: Se obtiene contraste adecuado de la arteria pulmonar y sus ramas. No se identifica defecto de llene sugerente de trombo. Relación ventrículo derecho - ventrículo izquierdo menor a 1. No se observa derrame pericárdico. Finas bandas atelectásicas subsegmentarias basales. No se observa derrame pleural ni evidencias de neumotórax. Neumoperitoneo laminar. Tronco de la arteria pulmonar de calibre normal.
Impresión diagnóstica: Examen negativo para tromboembolía pulmonar.